Informe de TC de tórax
Hallazgos: Árbol traqueo bronquial principal permeable. Parénquima pulmonar con múltiples nódulos no calcificados bilaterales de hasta 15 mm, algunos confluentes en LID, asociado a un patrón en vidrio esmerilado, de predominio en lóbulos inferiores. Superficies pleurales sin alteraciones. Grandes vasos mediastínicos de calibre normal. Corazón de tamaño normal. Pericardio sin alteraciones. No se observan linfonodos mediastínicos mayores a 10 mm. Esqueleto torácico sin alteraciones.
Impresión: Múltiples nódulos pulmonares y vidrio esmerilado de predominio bibasal compatible con neumonía por varicela.